Tomografía computada de tórax
Hallazgos: Árbol tráqueo-bronquial principal permeable. Atelectasia parcial del LSD. Leve engrosamiento de la pared bronquial en el LSD asociado a una discreta estenosis irregular del lumen con bronquiectasias cilíndricas e impactación mucosa escasa. Pulmones bien insuflados, sin imágenes de condensación ni nódulos. Leve enfisema centrolobulillar. Cisura pleural accesoria del LSD. Grandes vasos mediastínicos de trayecto normal.El tronco de la pulmonar mide 30 mm. Extensas calcificaciones aorticas, asociada a calcificaciones de las coronarias y de la válvula aórtica y mitral. No se observa derrame pleural. No se observa linfonodos mediastínicos aumentados de tamaño. Corazón de tamaño normal. Esófago distendido, con moderada cantidad de líquido. Cambios degenerativos de columna dorsal. Focos escleróticos en algunas vértebras dorsales de aspecto no agresivo, sugerentes de islotes de condensación.
Impresión: Examen sin evidencias de diseminación intratoracica de su patología de base. Atelectasia parcial y bronquiectasias del LSD. Leve enfisema centrolobulillar. Ateromatosis aórtica y coronaria.